INFORME DE TC DE TÓRAX
HALLAZGOS: Árbol traqueo-bronquial principal permeable. No se observa focos de condensación ni nódulos sospechosos. Leve engrosamiento septal liso pulmonar bilateral. Superficies pleurales y pericardio sin alteraciones. Corazón de tamaño normal. Grandes vasos mediastínicos de trayecto y calibre normales. No se observan linfonodos mediastínicos aumentados de tamaño. Esqueleto torácico sin evidencia de lesiones traumáticas ni destructivas. Pequeña hernia hiatal por deslizamiento. Quiste hepático de 10 mm en el segmento VII
IMPRESIÓN DIAGNÓSTICA: Leve engrosamiento septal bilateral, inespecífico, pudiera corresponder a leve edema. Pequeña hernia hiatal.